Tomografía computada de tórax

Hallazgos:
Tráquea y bronquios principales permeables. No se observa imágenes de condensación. Nódulos pulmonares bilaterales sin cambios de morfología ni tamaño al comparar con estudio anterior. No han aparecido otros nódulos. Superficies pleurales sin alteraciones, no hay derrame pleural Corazón de tamaño normal. Sin derrame pericárdico. Grandes vasos mediastínicos permeables. Calcificaciones en aorta descendente, vasos supraaórticos y en las arterias coronarias. No se observa linfonodos mediastínicos aumentados de tamaño. Reservorio de quimioterapia con extremo de catéter en vena cava superior. Pequeño nódulo tiroideo derecho de 7 mm, descrito en exámenes previos. Esqueleto torácico sin lesiones infiltrativas ni traumáticas.

Impresión:
Nódulos pulmonares bilaterales estables. Ateromatosis aortocoronaria.